Informe de TC de tórax
Hallazgos: Fracturas costales múltiples derechas. El hematoma de la pared torácica ha disminuido en la región inferior a la altura del corazón. La región de la colección pericostal en relación a los focos de fractura permanecen sin cambios importantes pero ha aumentado la colección que se observa por detrás del pectoral mayor a la altura de región mamaria, con densidad entre 37 y 47 UH. Derrame pleural derecho moderado con densidad de líquido. Leve derrame pleural izquierdo. Condensación atelectásica de los lóbulos inferiores. Corazón aumentado de tamaño. Ateromatosis de arterias coronarias. Cirugía de revascularización miocárdica.
Impresión: Disminución de la colección hemática en la base de la pared torácica y aumento de ésta en la región mamaria derecha con densidad compatible con sangramiento reciente. Moderado derrame pleural derecho y leve izquierdo. Cardiomegalia. Ateroesclerosis aórtica. Fracturas costales múltiples.